Descripción de hallazgos:
Árbol traqueo-bronquial principal permeable. No se observan focos de condensación ni nódulos sospechosos. Atelectasias subsegmentarias en lóbulo inferior izquierdo. Superficies pleurales y pericardio sin alteraciones. Corazón de tamaño normal. Grandes vasos mediastínicos de trayecto y calibre normales. No se observa linfoma mediastínicos, aumentado de tamaño. Esqueleto torácico sin lesiones traumáticas ni destructivas. Reservorio de quimioterapia la región pectoral derecha con extremo distal de catéter en aurícula derecha.

Impresión diagnóstica:
Examen sin signos de diseminación intratorácica. Atelectasias basales.